Tomografía computada de tórax

Descripción de hallazgos:
Vía aérea principal permeable. Leve engrosamiento de las paredes bronquiales. Engrosamiento pleuroparenquimatosos apicales bilaterales, de aspecto cicatricial. Enfisema paraseptal substancial con bulas de hasta 43 mm y centroacinar confluente. No se observan focos de condensación ni nódulos sospechosos. Atelectasias subsegmentarias basales izquierdas. Moderado neumotórax izquierdo con finos tabiques de predominio anterior y superior. Tubo de drenaje pleural con extremo distal en región apical posterior. No se observan derrame pleural. Corazón de tamaño normal. Pericardio fino. Calcificaciones coronarias. Grandes vasos mediastínicos de trayecto y calibre conservado. No se observa linfonodos mediastínicos aumentados de tamaño. Quiste renal derecho de 47 mm. Esqueleto torácico sin lesiones de aspecto agresivo. Moderado enfisema de las partes blandas de la pared torácica izquierda, asociado al ingreso del tubo.

Impresión diagnóstica:
Moderado neumotórax izquierdo tabicado. Enfisema pulmonar severo con bulas bilaterales. Ateromatosis coronaria. Quiste renal derecho.